INFORME DE TC DE TÓRAX

HALLAZGOS:
Adecuado opacificación de la arteria pulmonar y sus ramas, no observando defectos de llene compatibles con trombos. Tronco de la arteria pulmonar de 28 mm, de calibre normal. Cámaras cardíacas de tamaño normal. Calcificaciones coronarias. Placas calcificadas en aorta y vasos supraaórticos. Adenopatías hiliares derechas de hasta 12mm, posiblemente reactivas. Pericardio sin alteraciones. No se aprecia derrame pleural. Árbol traqueobronquial principal permeable. Persisten las opacidades en vidrio esmerilado predominantemente en lóbulos superiores, asociadas a algunos septos engrosados. Si bien se han resuelto algunas de las imágenes de condensación del aspecto basal posterior de los lóbulos inferiores, han aparecido bandas pleuroparenquimatosas subpleurales y algunas peribronquiales de predominio basal, asociadas a disminución del volumen pulmonar. Hernia hiatal con ascenso del fondo gástrico al tórax. En el torácico sin lesiones agresivas.

IMPRESIÓN DIAGNÓSTICA:
Examen sin evidencias de tromboembolismo pulmonar. Control de neumonía COVID 19 conocida, si bien han disminuido algunos focos de condensación basales, se aprecia persistencia de las opacidades en vidrio esmerilado superiores y aparición de bandas pleuroparenquimatosas bilaterales asociadas a disminución del volumen pulmonar. Resto sin cambios.